Descripción de hallazgos:
Examen técnicamente adecuado, con buena opacificación de la arteria pulmonar y sus ramas. No se observan defectos de llene de la arteria pulmonar y sus ramas compatibles con trombos. Tronco de la arteria pulmonar de 25 mm de diámetro. Cámaras cardiacas de tamaño aumentado, con relación VD/VI < 1. Pequeña cantidad de líquido pericárdico. Grandes vasos mediastínicos de calibre normal, con elongación de vasos supraaórticos. Ateromatosis calcificada aórtica y coronaria. No se observan linfonodos mediastínicos aumentados de tamaño. No se observa neumotórax ni derrame pleural. Artefacto de movimiento clínica evaluación del parénquima. Tráquea y bronquios principales permeables. Engrosamiento bronquial bilateral asociado a bronquiectasias cilíndricas e impactaciones mucosas en lóbulo inferior derecho y medio. No se observa imagen de condensación ni nódulos mayores de 5 mm. Atelectasia del lóbulo medio y atelectasias subsegmentarias bilaterales. Esqueleto torácico sin lesiones traumáticas ni de aspecto agresivo. Hernia hiatal mixta con ascenso del fondo y parte del cuerpo gástrico hacia el hemitórax izquierdo.

Impresión:
Examen sin evidencia de tromboembolismo pulmonar. Corazón aumentado de tamaño. Atelectasia del lóbulo medio. Hernia hiatal mixta.